Hallazgos:
Vía aérea principal permeable, secreciones traqueales. Leve engrosamiento parietal bronquial difuso y mínima dilatación bronquiolar basal izquierda, estas últimascon disminución de calibre de los vasos pulmonares. No se observa focos de condensación ni derrame pleural. Pequeños nódulos pulmonares bilaterales, el mayor en el segmento basal lateral del lóbulo inferior derecho subpleural de 7 mm, que no han variado desde 2016. Nódulo calcificado en el segmento basal posterior del lóbulo inferior izquierdo, benigno. No se identifica derrame pleural. Grandes vasos mediastínicos permeables y de calibre normal. Reservorio de quimioterapia en región pectoral derecha, con extremo de catéter en la unión cavo atrial superior. Corazón de tamaño normal, no se observa derrame pericárdico. No se observaron adenopatías ni lesiones óseas.

Impresión diagnóstica:
Pequeños nódulos pulmonares bilaterales, de naturaleza indeterminada, sin cambios. Algunos signos de enfermedad de la vía aérea.